Descripción de hallazgos: Examen con artefacto de movimiento, lo que limita la interpretación del estudio. Existe una adecuada opacificación de la arteria pulmonar y sus ramas. No se observan defectos de llene en el árbol arterial pulmonar compatibles con trombos. Tronco de la arteria pulmonar de 24 mm de diámetro. Cámaras cardiacas de tamaño conservado, con relación VD/VI < 1. Grandes vasos mediastínicos sin alteraciones. No se observan linfonodos mediastínicos aumentados de tamaño. Leve derrame pleural bilateral. Pericardio sin alteraciones. Árbol traqueo-bronquial principal permeable. Imágenes parchadas en vidrio esmerilado, hacia ambos lóbulos superiores e inferiores, con áreas de aparente atrapamiento aéreo, en este estudio sin fase espiratoria. Atelectasias subsegmentarias bibasales. Esqueleto torácico sin lesiones traumáticas ni infiltrativas evidentes.
Impresión: Examen sin evidencias de tromboembolismo pulmonar. Leve derrame pleural bilateral.